Informe de TC de tórax
Descripción de hallazgos: Vía aérea principal permeable. No se observa condensaciones ni nódulos sospechosos. Bandas atelectásicas en los lóbulos inferiores. No se observa derrame pleural. Superficie pleural lisa. Grandes vasos mediastínicos permeables y de calibre conservado. Placas de ateroma parcialmente calcificadas aórticas. Corazón de tamaño normal. Leve cantidad de líquido pericárdico. Linfonodos mediastínicos paratraqueales superiores e inferiores derechos, paraesofágicos, paraaórticos, subcarinales, hiliares, axilares y retropectorales bilaterales aumentados de tamaño hasta 20 mm en la región axilar izquierda, de leve mayor tamaño que en examen previo. Colección líquida de aproximadamente 40 x 19 mm en las partes blandas profundas de la región axilar izquierda, con leve aumento de densidad del tejido adiposo adyacente, posiblemente post quirúrgica. Aumento difuso de tamaño de la glándula tiroides, de parénquima heterogéneo. No se observa lesiones óseas infiltrativas.
Impresión diagnóstica: Adenopatías mediastínicas, hiliares y axilares bilaterales, de mayor tamaño que en examen previo. Colección líquida en las partes blandas de la región axilar izquierda. Ateromatosis aórtica. Bocio difuso.